Informe de TC de tórax

Hallazgos:
Árbol traqueobronquial principal permeable. Pulmones adecuadamente insuflados. Tenues opacidades en vidrio esmerilado en segmento basal posterior del LID y otro en relación al lóbulo medio. No se observan focos de condensación Imagen nodular poligonal en segmento medial del lóbulo medio de 7 mm, que puede corresponder a un linfonodo intrapulmonar. (215) Algunos nódulos calcificados menores a 4mm, de aspecto benigno. Superficies pleurales y pericardio sin alteraciones. Corazón de tamaño normal. Grandes vasos mediastínicos de trayecto y calibre normal. Linfonodos mediastínicos y axilares menores a 10 mm. Esqueleto torácico sin lesiones infiltrativas ni traumáticas evidentes. Nódulo tiroideo izquierdo hipodenso de 6 mm. Lesiones hipodensas hepáticas la de mayor tamaño de 10 mm, de aspecto quístico.

Impresión:
Tenues focos de vidrio esmerilado parcheados de aspecto inflamatorio con patrón concordante con neumonía COVID. Pequeño nódulo tiroideo izquierdo.